HALLAZGOS:
Árbol traqueo-bronquial principal permeable. Leve engrosamiento bronquial asociado a múltiples pequeñas imágenes nodulares, centrolobulillares, algunas de ellas con disposición en árbol en brote; más evidentes en ambos lóbulos superiores y segmentos superior del lóbulo inferior derecho. No se observan focos de condensación francos. No se identifica derrame pleural. Corazón de tamaño normal. No se observa derrame pericárdico. Grandes vasos mediastínicos de trayecto y calibre normales. No se observan linfonodos mediastínicos aumentados de tamaño. Esqueleto torácico sin lesiones.

IMPRESIÓN:
Leve engrosamiento bronquial y múltiples nodulillos centrolobulillares, compatible con bronquiolitis infecciosa.